INFORME DE TC DE TÓRAX

HALLAZGOS:
Traquea y bronquios permeables, de calibre conservado. Enfisema pulmonar de predominio centro-lobulillar y leve fibrosis basal. Bandas lineales de aspecto atelectásico basal posterior bilateral. No se observan focos de condensación ni nódulos sospechosos. No se observa derrame pleural. Grandes vasos del mediastino de trayecto normal. Aumento de calibre del tronco de la arteria pulmonar, mide 38 mm. Corazón de tamaño en el límite normal superior. Linfonodos hiliares y mediastínicos de tamaño normal. No se observan adenopatías supraclaviculares y axilares. La estructura ósea presenta un patrón lítico y esclerótico difuso, que compromete la columna, esternón y cinturas escapulares, con aspecto de una enfermedad neoplásica. Fracturas por aplastamiento parciales de T4, T6, T7, T10 y T12. Canal raquídeo amplio, sin ocupación. No se observan masas de partes blandas en la pared torácica.

IMPRESIÓN:
Compromiso difuso de la estructura ósea de aspecto neoplásico. Leve enfisema asociado a fibrosis basal. Aumento de calibre del tronco de la arteria pulmonar.